Informe de TC de tórax

Hallazgos:
Árbol traqueo-bronquial principales permeables. Cánula de traqueostomía bien posicionada. Sobredistensión del cuff. Vías venosas yugular y subclavia izquierda con extremo distal en aurícula derecha Sonda enteral con extremo distal a nivel infradiafragmatico Moderado a severo derrame pleural bilateral de mayor cuantía a derecha, asociado a atelectasias pasivas en el lóbulo medio y lóbulos inferiores. No hay hallazgos evidentes de un compromiso infeccioso Corazón de tamaño normal. Leve derrame pericardico Grandes vasos mediastínicos de trayecto y calibre normales. No se observa linfonodos mediastínicos aumentados de tamaño. Shunt portosistémico con una gruesa vena que nace de la porta drenando en el sistema ácigos. No se observan lesiones traumaticas ni infiltrativas evidentes.

Impresión diagnóstica:
Derrame pleural bilateral sin signos de tabicación. Atelectasia en ambos lóbulos inferiores y lóbulo medio asociado al derrame. Leve derrame pericárdico.